Descripción de hallazgos: Examen limitado por artefacto de movimiento respiratorio y estudio en espiración. Vía aérea central permeable. Disminución de volumen del pulmón derecho. Respecto a TC del 16 de noviembre de 2013, perisisten extensas opacidades en vidrio esmerilado pulmonares bilaterales de distribución difusa, agregándose múltiples focos de relleno alveolar de distribución parcheada, especialemente en el pulmón derecho y lóbulo superior izquierdo. También persiste engrosamiento septal y del intersticio axial pulmonar derecho. Leve derrame pleural derecho sin cambios significativos. Ha aparecido derrame pleural leve a izqueirda. Grandes vasos mediastínicos y vasos pulmonares principales de distribución y calibre sin cambios. Dilatación y defecto de llene central hipodenso en vena pulmonar del lóbulo inferior derecho sugerente de trombo. Corazón aumentado de tamaño, con prótesis valvular mitral y pulmonar. Escasa cantidad de líquido pericárdico, sin cambios. Linfonodos mediastínicos de tamaño normal. Clips quirúrgicos en mediastino. Electrodos epicárdicos. Alambres de cerclaje esternales continuos. Sonda enteral con extremo infradiafragmático.
Impresión diagnóstica: Compromiso alveolar multifocal bilateral de mayor cuantía que en estudios previos, con algunos focos de relleno alveolar de reciente aparición. Signos de edema pulmonar derecho. Derrame pleural bilateral leve. Posible trombosis venosa parcial pulmonar derecha. Cardiopatía congénita operada y anomalías congénitas vasculares sin cambios. Signos de hipertensión pulmonar.